INFORME DE TC DE TÓRAX
ANTECEDENTES CLÍNICOS: Hepatitis isquémica, derrame pleuropericárdico purulento. Se compara con examen del 11 de noviembre de 2017.
DESCRIPCIÓN DE HALLAZGOS: Vía aérea principal permeable. Tubo traqueal a 50 mm de la carina. Persiste condensación y atelectasia parcial de los lóbulos inferiores, mayor a izquierda y en la língula, en este último segmento hay algunos focos de condensación nodulares cavitados. Se han resuelto los focos de relleno alveolar del lóbulo superior derecho y lóbulo medio. Derrame pleural bilateral moderado, de leve menor cuantía, loculado. Tubo pleural derecho con extremo distal en la cisura menor. Tubo pleural izquierdo con extremo distal en la región anterior del lóbulo superior. Neumotórax leve bilateral. Grandes vasos mediastínicos permeables y de calibre conservado. Catéter central izquierdo con extremo distal en vena cava superior. Corazón de tamaño normal. Leve derrame pericárdico, de menor cuantía que en examen previo, con realce de las hojas pericárdicas. Tubo de drenaje pericárdico subxifoideo. Adenopatías mediastínicas e hiliares bilaterales de similar tamaño. Sonda enteral avanzada a abdomen. Moderado enfisema de partes blandas de la pared torácica. Esqueleto torácico sin lesiones de tipo infiltrativo.
IMPRESIÓN DIAGNÓSTICA: Derrame pleural bilateral moderado loculado, de menor cuantía. Disminución del derrame pericárdico. Resolución de los focos de relleno alveolar del lóbulo superior derecho y lóbulo medio. Foco de condensación cavitados en la língula. Condensación y atelectasia de los lóbulos inferiores. Leve neumotórax bilateral. Enfisema de partes blandas de la pared torácica. Resto del examen sin cambios significativos.